Descripción de hallazgos:
Árbol traqueo-bronquial principal permeable. Extenso y severo enfisema panancinar bilateral, que compromete la totalidad del parénquima pulmonar. Se observan múltiples bulas que comprometen ambos campos pulmonares, la mayor de ellas hacia el polo superior del pulmón izquierdo, sin cambios con respecto a examen previo. Además se observa foco relleno alveolar y broncograma aéreo comprometiendo todo el lóbulo inferior izquierdo. Impresiona tener un componente necrótico coleccionado hacia el segmento superior del lóbulo inferior izquierdo. Se observa realce pleural adyacente al foco antes descrito, sin cambios con respecto a examen previo. Actualmente no se visualiza bronquio del segmento superior del lóbulo inferior izquierdo, lo que puede estar en contexto de obstrucción por tapón mucoso. Corazón de tamaño normal. Grandes vasos mediastínicos de trayecto y calibre normales. Se observa un trombo en la rama arterial del segmento basal posterior del lóbulo inferior derecho, compatible con un trombo. El tronco de la arteria pulmonar mide 27 mm. Con una relación VD/VI menor a 1. Adenopatías mediastínicas paratraqueales izquierda y subaórticas, sin cambios. Catéter venosos yugular derecho con extremo distal en vena cava superior. Esqueleto torácico sin lesiones traumáticas ni infiltrativas evidentes.

Impresión:
Signos de tromboembolismo pulmonar de la rama del segmento basal posterior del LID, sin signos de sobrecarga derecha. Neumonía basal izquierda, con algunos signos de necrosis intrapulmonar, colecciones del segmento superior del lóbulo inferior izquierdo y pleuritis reactiva-inflamatoria adyacente, sin cambios. Obstrucción del bronquio del segmento superior del LII. Adenopatías mediastínicas. Extenso enfisema panlobulillar.